Informe de TC de tórax
Hallazgos: Árbol traqueo-bronquial principal permeable. No hay variación significativa en los nódulos pulmonares bilaterales que se controlan. No se observa foco de condensación, derrame pleural ni neumotórax. No se identifica linfonodos mediastínicos mayores de 10 mm. Corazón de tamaño normal. Sin derrame pericárdico. Calcificaciones en arterias coronarias. Grandes vasos mediastínicos de trayecto y calibre normal. Ateromatosis con placas calcificadas en arco aórtico y aorta descendente. Esclerosis de las plataformas vertebrales de cuerpos vertebrales lumbares superiores, inespecífica, sin cambios posiblemente degenerativa Persiste nódulo en el lóbulo tiroideo istmico hipodenso, que mide 20 mm en su diámetro mayor. Reservorio de quimioterapia subcutáneo pectoral derecho con extremo de catéter en vena cava superior.
Impresión diagnóstica: Nódulos pulmonares bilaterales, sin cambios. Nódulo tiroideo izquierdo. Ateromatosis aórtica y coronaria.